Tomografía computada de tórax

Hallazgos:
Árbol traqueo bronquial principal permeable. No se observa focos de condensación. Derrame pleural laminar izquierda y moderado a derecha, asociado a atelectasias pasivas de ambos lóbulos inferiores. No se observa engrosamiento pleural. Atelectasia subsegmentarias del lóbulo medio. No han aparecido nuevos nódulos de aspecto sospechoso. Algunos quistes enfisematosos en el pulmón derecho, el mayor esta en el lóbulo superior derecho, de hasta 14 mm. Corazón de tamaño normal. No se observa engrosamiento ni derrame pericárdico. Grandes vasos mediastínicos sin cambios. Vía venosa yugular izquierda con su extremo distal en vena cava superior. Sonda enteral con su extremo distal aparentemente en estómago. No se observa linfonodos mediastínicos o hiliares aumentados de tamaño. Esqueleto torácico sin lesiones óseas destructivas.

Impresión diagnóstica:
Derrame pleural bilateral mayor a derecha, asociado a atelectasias pasivas bilaterales. Atelectasias subsegmentarias del lóbulo medio. Leve enfisema pulmonar.